TC de tórax
Hallazgos: Árbol traqueo-bronquial principal permeable. Focos de condensación que comprometen casi la totalidad del lóbulo inferior izquierdo y segmento postero inferior de la língula, de bordes mal definidos, con pequeños nódulos adyacentes y engrosamiento cisural. Asimismo exista otro foco de condensación nodular del segmento posterior del lóbulo superior derecho, el cual mide 35 mm de diámetro, con halo en vidrio esmerilado, asociado a engrosamiento nodular cisural adyacente. Engrosamiento septal liso que compromete ambos ápices pulmonares. Pequeñas atelectasias subsegmentarias basales derechas de aspecto hipoventilatorio Leve derrame pleural inferior izquierdo. Pericardio sin alteraciones. Corazón aumentado de tamaño. Grandes vasos mediastínicos de trayecto y calibre normales. Multiples adenopatías mediastínicas pretraqueales y perivasculares, que miden hasta 11 mm. Adenopatía cervical yugular interna de hasta 10 mm. Esqueleto torácico sin lesiones traumáticas ni destructivas evidentes.
Impresión: Múltiples focos de condensación en las ubicaciones descritas asociado a adenopatías mediastínicas y engrosamiento cisural, que pueden tener un origen inflamatorio-infeccioso. El foco de condensación del pulmón derecho tiene morfología de masa y podría tener origen neoplásico. Para mejor caracterización se sugiere estudio con medio de contraste. Adenopatía cervical.